Informe de TC de tórax
Hallazgos: El examen confirma la presencia de una voluminosa hernia hiatal por deslizamiento, que el momento del examen mide aproximadamente 10 x12 x 7 cm, y contiene la totalidad del estómago, la cual mantiene en posición anatómica habitual. Hernias diafragmáticas posteriores bilaterales de contenido adiposo no complicadas. Aorta torácica de calibre normal, elongada y tortuosa, con calcificación leve del arco y segmento descendente. Troncos supraaórticos características habituales. Arteria pulmonar de calibre normal. Corazón de tamaño conservado. Múltiples linfonodos mediastínicos calcificados de aspecto residual. Árbol traqueobronquial principal permeable, banda parenquimatosa retráctil de aspecto cicatricial en ambos vértices pulmonares. Atelectasia subsegmentaria en segmento basal del lóbulo inferior izquierdo y segmento inferior de la língula. No se demostró consolidación pulmonar. Nódulo densamente calcificado en lóbulo superior izquierdo. No hay lesiones óseas destructivas. En las imágenes del abdomen superior se observan varios quistes hepáticos de aspecto simple, y una lesión quística de la cabeza del páncreas de aproximadamente 15 mm de aspecto no agresivo.
Impresión diagnóstica: Voluminosa hernia hiatal. Hernias diafragmáticas posteriores bilaterales no complicadas (Hernia de Bochdalek). Adenopatías mediastínicas calcificadas, indicadores de enfermedad granulomatosa antigua. Quiste pancreático.